Informe de TC de tórax
Hallazgos: Vena subclavia izquierda permeable, con estenosis en la confluencia yugulosubclavia, donde alcanzan un calibre de 4 mm. La vena yugular interna izquierda está permeable, pero es filiforme a nivel de su paso por delante de la clavícula. Trombosis crónica del tronco venoso braquiocefálico izquierdo y significativa disminución de calibre del tronco venoso braquiocefálico derecho, mide 5 mm. Vena yugular derecha con estenosis filiforme en casi todo su trayecto evaluable. La vena subclavia derecha permeable y tortuosas, con estenosis que alcanza un calibre de 4 mm a nivel de su paso entre la clavícula y el primer arco costal derechos. Vena cava superior permeable, estenótica con calibre que alcanza 10 mm. La vena ácigos y su cayado están permeables y de calibre habitual. Vena cava inferior también permeable, no se observa dilatación de las venas suprahepáticas. Desarrollo de numerosas venas colaterales en el mediastino superior y especialmente en las partes blandas de la pared torácica y región cervical inferior, que desembocan en la aurícula derecha a través del sistema de la vena ácigos. Esto se acompaña de marcado edema de las partes blandas del hemitórax superior izquierdo, con presencia de adenopatías cervicales inferiores en cadena mamaria interna izquierda, axilares y retropectorales izquierdas, que alcanzan hasta 40 mm. Aorta y vasos supraaórticos de calibre conservado. Ateromatosis aórtica y en el origen de la arteria subclavia izquierda. Ascenso del hemidiafragma izquierdo. Árbol traqueo-bronquial principal permeable. No se observa focos de condensación ni nódulos sospechosos. Atelectasias subsegmentarias basal posterior del lóbulo inferior derecho, basales posterior y lateral del lóbulo inferior izquierdo, asociadas a bronquiectasias cilíndricas. Superficie pleural y pericárdica sin alteraciones. Corazón de tamaño aumentado, por leve dilatación de la aurícula izquierda. Calcificaciones coronarias. No se observa lesiones óseas destructivas. Cambios degenerativos dorsolumbares, leve acuñamiento de algunas vértebras dorsales inferiores y medias. Engrosamiento mucoso del seno maxilar izquierdo, de aspecto inflamatorio.
Impresión: Signos de trombosis venosa crónica yugular interna, yugulo - subclavia y braquiocefálica bilateral y estenosis de la vena cava superior, con desarrollo de colaterales múltiples y signos de congestión linfática cervical y toracoabdominal izquierda, según lo descrito. Bronquiectasias bilaterales. Ateromatosis aortocoronaria.